HALLAZGOS:
Árbol tráqueo-bronquial principal permeable. Grandes vasos mediastínicos de trayecto y calibre normal. Tronco de la arteria pulmonar de 22 mm. Relación ventrículo derecho/ventrículo izquierdo menor a 1. Pulmones bien insuflados, sin imágenes de condensación. Nódulo de 3mm , poligonal, con aspecto de linfonodo, en el lóbulo inferior izquierdo. No se observa derrame pleural. No se observa linfonodos mediastínicos aumentados de tamaño. Corazón de tamaño normal. Imagen hipodensa hepáticas, que pudieran corresponder a quistes. No se observan imágenes sugerentes de tromboembolismo pulmonar.

IMPRESIÓN:
Examen sin hallazgos sugerentes de tromboembolismo pulmonar.